TC DE TÓRAX

HALLAZGOS:
Examen limitado por artefacto de endurecimiento del haz y respiración de la paciente Campos pulmonares hipo insuflados. Tubos de drenajes bilaterales con sus extremos distales en aspecto posterior del segmento superior del lóbulo inferior derecho y hacia el aspecto superior del lóbulo superior izquierdo. Árbol traqueo-bronquial principal permeable. Tubo endotraqueal con extremo distal a 54 mm de la carina. Leve a moderado derrame pleural izquierdo asociado a condensación del lóbulo inferior. Atelectasia subsegmentarias basal derecha. Aumento difuso de tamaño de cavidades cardiacas, prótesis valvular mitral y aórtica. Defecto de llene de la vena yugular interna derecha asociado a dilatación de ésta con oclusión parcial de su lumen y flujo laminar. Resto de grandes vasos mediastínicos de trayecto y calibre normales. Ateromatosis cálcica de la aorta y troncos supraaórticos No se observan linfonodos mediastínicos aumentados de tamaño. Catéter venoso central subclavio izquierdo con extremo distal en vena cava inferior. Sonda enteral con extremo distal infradiafragmático. Lesiones blásticas en forma difusa en cuerpos vertebrales.

IMPRESIÓN DIAGNÓSTICA:
Signos de trombosis venosa de la vena yugular interna derecha Leve a moderado derrame pleural izquierdo asociado a condensación pasiva del lóbulo inferior. Ateromatosis cálcica de la aorta y troncos supraórticos. Lesiones blásticas difusas en columna dorsal